INFORME DE TC DE TÓRAX
HALLAZGOS: Árbol traqueo-bronquial principal permeable, con discreta dilatación de tráquea y bronquios principales. Al comparar con estudio anterior ha progresado significativamente el compromiso fibroso, con extensa panalización en este control y bronquiectasias por tracción. Persisten los focos de ocupación del espacio aéreo en las regiones superiores, que han aumentado levemente y que se asocian a progresión de la fibrosis también a este nivel. No se han agregado nódulos ni imágenes de atrapamiento aéreo. No hay derrame pleural. Grandes vasos del mediastino de calibre conservado. Placas de calcio en la pared aórtica. Corazón aumentado de tamaño a expensas de cavidades derechas. No se observan linfonodos. Corazón aumentado de tamaño, a expensas del crecimiento de ambas cámaras derechas. Calcificaciones del anillo valvular aórtico. No se observa derrame pericárdico. Los linfonodos mediastínicos levemente aumentados de tamaño. Nódulo tiroideo derecho de 10 mm. Aerobilia. No se observan lesiones óseas.
IMPRESIÓN: Enfermedad pulmonar intersticial con extensa fibrosis, con signos de progresión significativa al comparar con estudio anterior. Sus características radiológicas impresionan en el contexto de una UIP asociada a fibroelastosis pleuropulmonar. Ateromatosis aortica y de los tronco supraaórticos.